TC de tórax
Hallazgos: Vía aérea principal permeable. Algunas bronquiectasias cilíndricas en el segmento anterior del lóbulo superior izquierdo, lóbulo medio y lóbulos inferiores. No se observa focos de condensación ni nódulos sospechosos. Pequeños nódulos menores de 4 mm en los lóbulos superiores. Imágenes quísticas pulmonares bilaterales, inespecíficas. Derrame pleural bilateral leve a moderado, sin signos de organización. Superficie pleural lisa. La aorta ascendente está levemente dilatada, mide 40 mm, restantes vasos del mediastino de calibre conservado. Placas de ateroma calcificadas parietales aórticas y en arterias coronarias. Corazón de tamaño normal. Leve derrame pericárdico. Hernia hiatal por deslizamiento. No se observa adenopatías mediastínicas, hiliares o axilares. Aumento de densidad del tejido adiposo subcutáneo de la pared toracoabdominal compatible con edema. Engrosamiento del plano cutáneo en las regiones mamarias, principalmente izquierda. No se observa lesiones óseas infiltrativas.
Impresión diagnóstica: Derrame pleural bilateral leve a moderado. Bronquiectasias bilaterales. Leve dilatación de aorta ascendente. Ateromatosis aortocoronaria. Hernia hiatal.